Informe de TC de tórax

Hallazgos:
Árbol tráqueo-bronquial principal permeable. Grandes vasos mediastínicos de trayecto y calibre normal. Escasas placas ateromatosas calcificadas en las paredes aorticas Pulmones bien insuflados, sin sombras de condensación. Dos nódulos de 4 mm en el segmento superior del lobulo inferior derecho. Nódulo de 5 mm en el segmento basal anteromedial del lobulo inferior izquierdo. Nódulo de 3 mm en la periferia del segmento lingular superior. No se observa derrame pleural. No se observa linfonodos mediastínicos aumentados de tamaño. Corazón de tamaño normal.

Impresión:
Pequeños nódulos pulmonares de naturaleza indeterminada. Ateromatosis calcica aortica.